Tomografía computada de tórax
Descripción de hallazgos: Árbol tráqueo bronquial de calibre normal, permeables. Vasos supraaórticos y grandes vasos mediastínicos de calibre conservado, permeables. No se observan linfonodos mediastínicos aumentados de tamaño. Corazón de tamaño normal. Los pulmones se observan adecuadamente expandidos. Patrón reticular intralobulillar asociado a bronquioloectasias por tracción y escasas zonas de panalización. El compromiso es distribución preferentemente cortical y en las bases, con algunas áreas parchadas en los segmentos anteriores de los lóbulos superiores. Además se observa opacidades parchadas en vidrio esmerilado, comprometiendo ambos pulmones. No observo imágenes sugerentes de condensación ni de derrame.
Impresión diagnóstica: Los hallazgos descritos son compatibles con enfermedad pulmonar relacionada a su enfermedad de base. Las zonas de reticulo, bronquioloectasias por traccion y el panal son sugerentes de fibrosis, sin embargo, las áreas de vidrio esmerilado pueden traducir compromiso agudo.